Tomografía computada de tórax
Hallazgos: Tráquea y árbol bronquial principal permeable. Parénquima sin focos de condensación o nódulos sospechosos. Pequeñas imágenes nodulares bilaterales conocidas, sin cambios. Atelectasias subsegmentarias en ambas bases con leve opacidad en vidrio esmerilado de aspecto hipoventilatorio. Pleura y pericardio sin alteraciones. Corazón de tamaño normal. Aorta torácica de trayecto y calibre normal, con placas de ateroma calcificadas. Arteria pulmonar de calibre normal. Linfonodos mediastínicos e hiliares de tamaño normal. Pared torácica sin alteraciones. Cambios degenerativos de columna dorsal.
Impresión: Control de cáncer de ovario, sin evidencia de diseminación torácica. Nódulos pulmonares bilaterales inespecíficos, sin cambios. Atelectasias subsegmentarias bibasales. Ateromatosis aórtica calcificada.